Tomografía computada de tórax

Antecedentes:
COVID 19 +, sincope.

Hallazgos:
Adecuada opacificación de la arteria pulmonar y sus ramas principales, no identificando defectos de llene categóricos en el árbol arterial sugerentes de tromboembolismo. Corazón de tamaño normal. Adecuada relación de las cámaras ventriculares (VD / VI menor de 1). Tronco de la arteria pulmonar aumentado de calibre, mide 33 mm. Aorta torácica de calibre normal en todos sus segmentos, con algunas placas ateromatosas mixtas en arco y aorta descendente. Pericardio fino, sin derrame. No se observa derrame pleural. Árbol traqueobronquial principal permeable. Artefacto de movimiento e hipoinsuflación que limitan parcialmente la evaluación. En este contexto no identifico focos de condensación. Tenues opacidades en vidrio esmerilado bilateral de predominio superior y ubicación central. También se aprecian algunas hacia la periferia en lóbulos superiores. Opacidades hacia el aspecto posterior de ambos lóbulos inferiores, pero que pueden ser de origen hipoventilatorio. Engrosamiento liso de los septos, posiblemente congestivo. No observo nódulos mayores de 6 mm. Linfonodos mediastínicos menores de 10 mm. Esqueleto torácico sin lesiones agresivas. Cambios degenerativo multisegmentaria la columna y fractura con aplastamiento de un cuerpo vertebral lumbar.

Impresión:
Estudio negativo para tromboembolismo pulmonar. Algunos signos de congestión pulmonar. Opacidades en esmerilado de predominio superior y central, que pueden estar en contexto de congestión. Un origen inflamatorio infeccioso inicial no es descartable aunque parece menos probable. Dilatación del tronco de la arteria pulmonar. Ateromatosis aórtica.